Hallazgos: Tráquea permeable. Lobectomía superior derecha. Bronquiectasias y atelectasia secuelar del lóbulo inferior derecho. La imagen quística y la opacidad nodular del lóbulo medio no presentan cambios. Opacidades lineales irregulares de aspecto cicatricial en el lóbulo inferior izquierdo. Los nódulos pulmonares derechos se observan de leve mayor tamaño, uno inferior que mide 7 mm en lóbulo inferior, medía 6 mm. Otro más superior de 5.5 mm, mide 7.5 mm Cambios post pleurodesis y leve derrame pleural derecho sin cambios. Grandes vasos mediastínicos de calibre conservado. Corazón de tamaño normal. Linfonodos mediastínicos de tamaño normal. Catéter de reservorio de quimioterapia en hemitórax superior izquierdo con catéter con extremo distal en vena cava superior.
Impresión: Control de neoplasia pulmonar, con leve aumento de tamaño de los nódulos pulmonares derechos.